Informe de TC de tórax
Hallazgos: Vía aérea principal permeable. Escasas secreciones traqueales. Tubo traqueal con extremo distal bien posicionado a 24 mm de la carina. Ha aparecido vidrio esmerilado difuso, de distribución peribroncovascular asociado a leve engrosamiento septal apical y basal bilateral. Se ha desarrollado derrame pleural bilateral moderado a severo, con componente cisural a derecha. Atelectasias pasivas parciales que comprometen el aspecto más posterior de lóbulos superiores e inferiores. Grandes vasos mediastínicos permeables y de calibre normal. Catéteres venosos yugular y de inserción periférica derechos, con extremos distales en aurícula derecha. Corazón de tamaño normal, con leve derrame pericárdico. Linfonodos mediastínicos de tamaño normal. Sonda enteral con extremo distal a nivel infradiafragmático. No se observa lesiones óseas de aspecto agresivo.
Impresión diagnóstica: Signos de edema pulmonar asociados a derrame pleural bilateral moderado a severo, con atelectasias pasivas parciales de lóbulos superiores e inferiores. Leve derrame pericárdico. Resto sin cambios significativos.